TOMOGRAFÍA COMPUTADA DE TÓRAX
HALLAZGOS: Árbol traqueobronquial permeable. Pulmones adecuadamente insuflados, sin imágenes de condensación ni nódulos sospechosos. Escaso enfisema paraseptal, asociado a signos de bronquiolitis respiratoria. Tenue opacidad mal delimitada en el esmerilado de predominio basal. Superficies pleurales y pericardio sin alteraciones. Corazón de tamaño normal. Grandes vasos mediastínicos de trayecto y calibre normales. Discretas placas calcificadas de la aorta descendente. No se observan linfonodos mediastínicos ni hiliares aumentados de tamaño. Linfonodo submandibular derecho aumentado de tamaño, de aspecto reactivo, mide 15 mm en su diámetro mayor. Esqueleto torácico sin lesiones traumáticas ni destructivas. Leves cambios degenerativos de la columna, de predominio dorso-lumbar. Incidentalmente se evidencia en el lóbulo hepático izquierdo un quiste de aspecto simple de 14 mm.
IMPRESIÓN DIAGNÓSTICA: Leve enfisema pulmonar, asociado a signos de bronquiolitis respiratoria y escaso componente de neumonía descamativa, entidades vinculadas al hábito tabáquico. Leve ateromatosis cálcica de la aorta.